Tomografía computada de tórax

Hallazgos:
Corazón levemente aumentado de tamaño, vasos del mediastino de calibre y trayecto normal, calcificación del arco aórtico. No se observa adenopatías mediastínicas, hay ganglios de menos de 10 mm en región prevascular, hilio pulmonar, que no presentan variaciones respecto a control previo. Esófago torácico difusamente dilatado. Reservorio de quimioterapia en pared torácica superior derecha con extremo distal de catéter insinuado en la aurícula derecha. Calcificación del anillo de la válvula mitral. Pulmones insuflados, con opacidades peribronquiales en vidrio esmerilado en el lóbulo superior izquierdo y en menor medida el lóbulo inferior izquierdo, sin observar nódulos sospechosos en este estudio. No se mostró lesiones óseas.

Impresión diagnóstica:
Sin evidencia actual de diseminación torácica. Ganglios mediastínicos estables. Opacidades pulmonares en lóbulo superior izquierdo de aspecto inflamatorio infeccioso.